Informe de TC de tórax

Hallazgos:
Se logra adecuado contraste a nivel de arteria pulmonar y ramas segmentarias. No se observan defectos de llene sugerentes de trombos. Corazón aumentado de tamaño a expensas de las cavidades izquierdas, sin desviación de septo y con relación VD/VI menor a 1. Calcificaciones del anillo valvular aórtico y mitral. Árbol tráqueo-bronquial principal permeable. Grandes vasos mediastínicos de trayecto y calibre normal. Arteria pulmonar a nivel de la bifurcación de calibre normal, con diámetro de 26 mm a nivel del tronco. Aorta ascendente de 30 mm y descendente de 21 mm de diámetro. Moderada calcificación del arco aortico y aorta descendente. Pulmones bien insuflados, sin imágenes de condensación. Banda atelectásica en segmento lingular. Dos quistes pulmonares de contenido aéreo, el mayor de 9 mm en lóbulo inferior izquierdo. Dos nódulos pulmonares de 6 mm de diámetro, uno en vidrio esmerilado y otro sólido en lóbulo superior izquierdo. Minimo derrame pleural bilateral, ascitis abdominal. No se observa linfonodos mediastínicos aumentados de tamaño.

Impresión:
Examen negativo para tromboembolismo pulmonar. Calcificaciones del anillo valvular aórtico y mitral. Cardiomegalia. Banda atelectásica del segmento lingular. Pequeños quistes pulmonares de contenido aéreo. Nódulos pulmonares en lóbulo superior izquierdo, uno de ellos subsólido.